TC de tórax
Hallazgos: Traquea y bronquios permeables y de calibre normal. En el parénquima pulmonar se observan múltiples nódulos, algunos de ellos cavitados. El nódulo cavitado de mayor tamaño se ubica en el segmento apico posterior del lóbulo superior izquierdo, mide 9 mm de diámetro. El nódulo de mayor tamaño no cavitado se observa en este mismo segmento y mide 8 mm. No se observan focos de condensación ni signos de neumopatia intersticial. Grandes vasos de configuración y calibre conservado. Ateromatosis aórtica y de arterias coronarias. Corazón de tamaño normal. No se observa linfonodos hiliares o mediastínicos aumentados de tamaño. En el arco posterior de la octava costilla derecha se observa una lesión insuflante, que no compromete la cortical, que mide 2 cm de diámetro aproximadamente. Disminución de altura del cuerpo vertebral de T11 asociado a osteopenia difusa.
Impresión diagnóstica: Nódulos pulmonares bilaterales, algunos de ellos cavitados, que dado el contexto del paciente son sospechosos de enfermedad metastásica Osteopenia difusa asociado a aplastamiento vertebral parcial de T11. Lesión insuflante inespecífica en el arco posterior de la octava costilla derecha.